Informe de TC de tórax
Hallazgos: Traquea permeable. Grandes vasos mediastínicos de trayecto y calibre normal. Pulmones bien insuflados. Estenosis del bronquio segmentario apicoposterior en el lóbulo superior izquierdo con broncoceles a distal y banda atelectásica asociada a bronquectasias. Nódulo sólido de 20 mm en el segmento superior del lóbulo inferior derecho, adherido a la pleura adyacente, con centro hipodenso y realce periférico con el contraste. En control posterior precoz presenta cavitación de la zona central con una pared de 4mm de grosor aproximado. En el parénquima adyacente al nódulo se observan opacidades centrolobilillares sugerentes de origen inflamatorio, probablemente infeccioso. No se observa derrame pleural. No se observa linfonodos mediastínicos aumentados de tamaño. Corazón de tamaño normal.
Impresión diagnóstica: Nódulo pulmonar cavitado en el LID asociado a opacidades centrolobulillares adyacentes, sugerente de origen inflamatorio-infeccioso. Estenosis del bronquio segmentario apicoposterior probablemente de origen cicatricial.